Tomografía computada de tórax
Hallazgos: Árbol traqueo-bronquial principal permeable. Pequeñas bronquiectasias cilíndricas aisladas en lóbulo medio. Tenues focos de vidrio esmerilado peribroncovasculares en los segmentos basales del LID. Nódulo de 2mm en el segmento superior del lóbulo inferior derecho (imagen 82), indeterminado. No se observan nódulos sospechosos. Escasos cambios fibróticos periosteofíticos en lóbulo inferior derecho. Superficies pleurales y pericardio sin alteraciones. Corazón de tamaño normal. Grandes vasos mediastínicos de trayecto y calibre normales. Pequeña placa calcificada en arco aórtico. No se observan linfonodos mediastínicos aumentados de tamaño. Tiroides aumentada de tamaño, con nódulo tiroideo derecho de 13mm. Esqueleto torácico sin lesiones traumáticas. Cambios degenerativos con osteofitos prominente hacia anterior del los cuerpos vertebrales. Lesión esclerótica en el cuerpo de la escápula izquierda de 4mnm de diámetro que impresiona corresponder a foco de enostosis. Pequeña hernia de Bochdalek derecha con contenido adiposo.
Impresión: Tenues focos de vidrio esmerilado basales derechos que pudieran ser de origen inflamatorio. Pequeñas bronquiectasias cilíndricas aisladas en lóbulo medio. Nódulo tiroideo derecho. Ateromatosis aórtica.